Informe de TC de tórax

Antecedentes:
Shock séptico. Deterioro ventilatorio.

Descripción de hallazgos:
Tubo traqueal bien situado. Enfisema pulmonar centrolobulillar y paraseptal. Opacidades lineales y leve dilatación bronquial en el lóbulo medio, de aspecto cicatricial. Pequeño nódulo de 5 mm en el lóbulo medio (imagen 182). Derrame pleural bilateral mayor a derecha con atelectasia en ambos lóbulos inferiores. La atelectasia del lado izquierdo es algo mayor de lo esperado para el derrame y se observa ocupación bronquial del segmento basal posterior por secreciones. Aorta torácica y arteria pulmonar de calibre conservado. Placas de ateroma en la pared aórtica y arterias coronarias. Vía venosa con extremo en vena cava superior. Corazón de tamaño normal. No se observan adenopatías hiliares o mediastínicas. Glándula tiroides de estructura heterogénea. No se observan lesiones óseas destructivas.

Impresión:
Enfisema pulmonar. Derrame pleural bilateral leve. Atelectasia en ambos lóbulos inferiores, mayor a izquierda. Aterosclerosis aórtica y coronaria.